Tomografía computada de tórax
Hallazgos: Árbol traqueo-bronquial principal permeable. Tráquea de morfología en vaina de sable. Engrosamiento difuso de las paredes bronquiales. Pulmones adecuadamente insuflados, sin imágenes de condensación ni nódulos sospechosos. Enfisema pulmonar de predominio centro acinar en los lóbulos superiores. Algunas opacidades reticulares en la región medial del lóbulo inferior derecho, en relación a osteofitos prominentes. No se identifica derrame pleural. Corazón de tamaño normal. Pericardio sin alteraciones. Ateromatosis de arterias coronarias. Grandes vasos mediastínicos de trayecto y calibre normales. Ateromatosis aórtica y de troncos supraaórticos. No se observan linfonodos mediastínicos aumentados de tamaño. Linfonodos axilares levemente aumentados de tamaño. Esqueleto torácico sin lesiones traumáticas ni infiltrativas evidentes. Cambios degenerativos de la columna dorsal. Hernia hiatal por deslizamiento. Signos de daño hepático crónico.
Impresión: Enfisema pulmonar. Ateromatosis aorto-coronaria y de troncos supraaórticos. Linfonodos axilares levemente aumentados de tamaño.